Tomografía computada de tórax

Hallazgos:
Adecuado contraste de arteria pulmonar hasta sus ramas segmentarias. Arteria pulmonar y sus ramas lobares y segmentarias permeables, de calibre y trayecto conservados, sin imágenes intraluminales sugerentes de trombos. Arteria pulmonar a nivel de la bifuracion mide 29 mm. Aorta de trayecto y calibre normales Cavidades cardíacas de características habituales. No observo linfonodos mediastinicos aumentados de tamaño. Tráquea y bronquios principales permeables. Pequeña area de relleno alveolar, periferico en lingala, inespecifico. En el segmento anterior del lóbulo superior izquierdo existe una hipodensidad de 2 cm, de pared fina, sin trama pulmonar en su interior. Resto de los pulmones no presentan nódulos ni focos de condensación. Como variante anatómica se identifica hernia diafragmática posterior bilateral, que contienen tejido adiposo. En cortes abdominales altos, se observa un cálculo de 8 mm renal derecho y dos de 4 mm a izquierda.

Impresión:
Exámen sin evidencias de TEP. Pequeña bulla pulmonar izquierda. Nefrolitiasis bilateral.